DESCRIPCIÓN DE HALLAZGOS: Árbol traqueo permeable, de calibre conservado. Vasos supraaórticos de configuración habitual, permeables. Aorta de calibre conservado. Arteria pulmonar de calibre normal, permeable. No se identifican linfonodos mediastínicos mayores a 10 mm. Nódulo pulmonar menor de 5 mm en el segmento apical del lobulo superior derecho. Dos nódulos pulmonares menores de 5 mm en el segmento apicoposterior del lóbulo superior izquierdo. No observo signos de derrame pleural No observo signos de neumotórax.
IMPRESIÓN: Pequeños nódulos pulmonares de aspecto indeterminado en los segmentos mencionados.